TC DE TÓRAX
HALLAZGOS: Se logra adecuada opacificación de la arteria pulmonar y sus ramas principales. Defecto de llene hipodenso y central, en la rama de la arteria pulmonar para el lóbulo inferior izquierdo, con extensión a ramas segmentarias principales, compatible con tromboembolismo agudo. Tronco de la arteria pulmonar de 24 mm de diámetro. El resto de los grandes vasos mediastínicos sin alteraciones. Corazón de tamaño conservado, con relación VD/VI < 1. Finas calcificaciones de la aorta y arterias coronarias. Adenopatías mediastínicas multicompartimentales, e hiliares bilaterales, no confluentes de mayor tamaño mide 11 mm en su eje menor, localizada en la región subcarinal. No se observa derrame pleural. Árbol traqueo-bronquial principal permeable. No se observa imágenes de condensación. Tenue patrón micronodular de distribución perilinfática, de predominio en ambos lóbulos superiores. Hemangioma del cuerpo vertebral T12 y exostosis ósea del cuarto arco costal izquierdo, con el aspecto de un encondroma.
IMPRESIÓN: Examen positivo para tromboembolismo pulmonar, sin evidencia de sobrecarga del VD. Adenopatías mediastínicas e hiliares asociado a patrón micronodular pulmonar, plantea sarcoidosis.